TC DE TÓRAX
HALLAZGOS: Vía aérea principal permeable. No se observa imágenes de condensación ni nódulos sospechosos mayores de 3 mm. Superficies pleurales sin alteraciones. Corazón aumentado de tamaño. No se aprecia derrame pericárdico. Calcificaciones en vasos coronarios. Marcapasos bicameral en región pectoral izquierda, con extremos distales de sus electrodos en aurícula y ventrículo derechos. Grandes vasos mediastínicos de calibre normal. Ateromatosis aórtica y de vasos supraaórticos. No se identifica linfonodos mediastínicos mayores de 10 mm. No se observa lesiones óseas traumáticas ni destructivas. Cambios postquirúrgicos de bypass gástrico y hernia hiatal. Tiroides aumentada de tamaño.
IMPRESIÓN DIAGNÓSTICA: Estudio torácico sin hallazgos relacionados a vasculitis. Cardiomegalia. Ateromatosis aortocoronaria y de vasos supraaórticos. Bocio.